Hallazgos: Árbol traqueo-bronquial principal permeable. La masa paravertebral derecha ha aumentado de tamaño en forma significativa. Mide 67 x 45 x 105 mm, (previamente medían 37 x 28 x 70 mm). La masa pectoral derecha infiltra los músculos pectorales y la pared torácica, con compromiso litico del arco anterior de la segunda costilla. Actualmente mide 45 x 39 x 52 mm (medía 34 x 31 x 37 mm). Ascenso de la cupula frenica derecha. Condensación y atelectasia de segmentos basales del lóbulo inferior derecho. Cambios post pleurodesis. Corazón de tamaño normal. Leve derrame pericárdico. No se observa derrame pleural. Grandes vasos mediastínicos de trayecto y calibre normales. Adenopatía de 14 mm con calcificación periférica en región hiliar derecha. Cambios postquirúrgicos esternales . Nódulo en segmento apical del LSD de 5 mm. sin cambios. Dos nódulos en segmento apicoposterior izquierdo de 3 mm. sin cambios
Impresión: Masas de aspecto neoplásico paravertebral y de la region pectoral derecha de mayor tamaño en comparación con examen previo Nódulos pulmonares de naturaleza indeterminada estables . Adenopatía hiliar derecha. Cambios postquirúrgicos esternales derechos.